TC DE TÓRAX
ANTECEDENTES CLÍNICOS: Compromiso de conciencia. Sospecha de microaspiración.
HALLAZGOS: Tubo orotraqueal posicionado a 24 mm de la carina. Vía aérea central principal permeable, con algunas escasas secreciones traqueobronquiales. Algunas bronquiectasias y bronquioloectasias biapicales en relación a los cambios descritos y otras en segmento medial del lóbulo medio. Enfisema pulmonar centroacinar sustancial y leve paraseptal. Bandas parenquimatosas apicales bilaterales que determinan retracción y pérdida de volumen, impresionan de origen cicatricial. También se aprecian algunas bandas parenquimatosas retráctiles en relación a las cisuras derechas. Leve derrame y posible engrosamiento pleural izquierdo asociado a imágenes de atelectasia en base pulmonar. Derrame laminar derecho. Leve derrame pericárdico. Aorta torácica de calibre normal, con placas calcificadas parietales que son algo mayores en el arco y aorta descendente. También se observan calcificaciones en vasos supraaórticos. Corazón de tamaño normal. Calcificaciones en vasos coronarios. Linfonodos mediastínicos menores de 10 mm. Hernia hiatal por deslizamiento. Severos cambios degenerativas en columna dorsal, con fractura y aplastamiento de al menos 5 cuerpos vertebrales dorsales, uno de ellos (T 11) con densidad heterogénea. Glándula tiroides heterogénea, con nódulos hipodensos, el mayor de 11 mm en lóbulo izquierdo. Disminución del tamaño renal bilateral, mayor a izquierda.
IMPRESIÓN: Cambios pleuroparenquimatosos biapicales, de aspecto cicatricial. Moderado enfisema pulmonar. Leve derrame pleural bilateral, mayor a izquierda. Leve derrame pericárdico. Ateromatosis aórtica, coronaria y de vasos supraaórticos. Hernia hiatal. Múltiples fracturas en cuerpos vertebrales dorsales. Fractura y alteración difusa de la densidad ósea del cuerpo vertebral de T11, de naturaleza indeterminada. Nódulos tiroideos bilaterales.